TC de tórax

Hallazgos:
Examen técnicamente adecuado, con buena opacificación de la arteria pulmonar y sus ramas principales. Se observan defectos de llene en el árbol arterial pulmonar compatibles con trombos en ramas segmentarias basales bilaterales, lóbulo medio, lingula y segmento apicoposterior del LSI. Tronco de la arteria pulmonar de 36 mm de diámetro. Cámara cardiaca derecha aumentada de tamaño, con relación VD/VI mayor a 1. Grandes vasos mediastínicos de disposición normal. No se observan linfonodos mediastínicos aumentados de tamaño. Superficies pleurales y pericardio sin alteraciones. Árbol traqueo-bronquial principal permeable. Imágenes en vidrio esmerilado parchadas bilaterales y atelectasias basales subsegmentarias que pueden estar en contexto de infarto pulmonar. Cateter venoso derecho con extremo en aurícula derecha. Tubo traqueal con extremo a 27 mm de la carina. Fracturas costales de los arcos anteriores de las costillas 3ª, 4ª y 5ª derecha y 3ª izquierda. Nodulos tiroideos bilaterales.

Impresión diagnóstica:
Tromboembolismo pulmonar de aspecto agudo de ramas segmentarias de la arteria pulmonar bilateral asociada a signos de sobrecarga ventricular, hipertensión pulmonar e imágenes que pueden estar en contexto de infarto pulmonar. Fracturas costales múltiples. Nódulos tiroideos bilaterales.